INFORME DE TC DE TÓRAX

Antecedentes clínicos de lupus. Evaluar compromiso pulmonar. Hallazgos. Tráquea y bronquios de calibre normal, permeables. Bandas atelectásicas en segmento medial del lóbulo medio. Pequeños nódulos centrolobulillares con densidad en vidrio esmerilado en segmento anterior del lóbulo superior derecho. No se identifica áreas de condensación, tampoco signos de enfermedad pulmonar intersticial. Pequeño nódulo de 3 mm en el segmento basal anteromedial del lóbulo inferior izquierdo. No se observa nódulos de carácter sospechoso. No hay evidencias de derrame pleural. Pequeños engrosamientos pleuropulmonares apicales bilaterales, algo mayores a derecha, inespecíficos. Pequeñas hernias de Bochdalek posterolaterales bilaterales, con contenido adiposo. Corazón de tamaño normal. No hay evidencia derrame pericárdico. Arteria pulmonar de calibre conservado. Aorta de calibre y trayecto normales. No se identifica adenopatías en el mediastino. Linfonodo calcificado axilar izquierdo. No se observa lesiones óseas destructivas.

IMPRESIÓN DIAGNÓSTICA:
Signos de bronquiolitis en el lóbulo superior derecho.